Informe de TC de tórax

Hallazgos:
Examen técnicamente adecuado, con buena opacificación de la arteria pulmonar y sus ramas. Se observa defectos de llenado parcial, asociado a dilatación en ramas arteriales segmentarias para el segmento anterior del LSD, segmento basal lateral del LID y segmento apicoposterior del LSI compatible con trombos agudos. Tronco de la arteria pulmonar de 26 mm de diámetro. Relación VD/VI < 1. Ambos valores en rango normal. Grandes vasos mediastínicos sin alteraciones. No se observan linfonodos mediastínicos aumentados de tamaño. Corazón de tamaño normal. Superficies pleurales y pericardio sin alteraciones. Árbol traqueo-bronquial principal permeable. Pulmones adecuadamente insuflados, sin imágenes de condensación ni nódulos. Hernia hiatal por deslizamiento. Esqueleto torácico sin lesiones.

Impresión:
Tromboembolismo pulmonar segmentario según lo descrito. Hernia hiatal por deslizamiento.